HALLAZGOS:
Árbol traqueo- bronquial principal es permeable. Secreciones a nivel de la tráquea. Pulmones adecuadamente insuflados, sin imágenes de condensación ni nódulos sospechosos. Moderado de enfisema centrolobulillar y paraseptal, mayor hacia los lóbulos superiores. Signos de enfermedad pulmonar intersticial caracterizado por engrosamiento septal inter e intralobulillar de distribución periférica, mayor a hacia las bases asociado a bronquiolectasias por tracción hacia los lóbulos inferiores. Escaso panal. Pequeño foco de condensación en el lóbulo superior derecho y lóbulo inferior derecho, de aspecto inflamatorio. Superficies pleurales y pericardio sin alteraciones. Corazón de tamaño normal. Grandes vasos mediastínicos de trayecto y calibre normales. No se observan linfonodos mediastínicos aumentado de tamaño. Linfonodos paratraqueales derechos altos, de hasta 5 mm de diámetro menor. Esqueleto torácico sin lesiones traumáticas ni destructivas. Sonda enteral visible hasta duodeno.

IMPRESIÓN DIAGNÓSTICA:
Signos de enfermedad pulmonar intersticial, con patrón de enfisema asociado a fibrosis. Pequeños focos de aspecto inflamatorio infeccioso en lóbulo campo pulmonar derecho.